TC de tórax

Descripción de hallazgos:
Examen técnicamente adecuado, con buena opacificación de la arteria pulmonar y sus ramas. No se observan defectos de llene en el árbol arterial pulmonar compatibles con trombos. El tronco de la arteria pulmonar mide 28 mm de diámetro. Cámaras cardíacas de tamaño conservado, con relación VD/VI menor a 1. Ateromatosis calcificada del arco aórtico. Severa distorsión de la arquitectura pulmonar, caracterizado por presencia de panalización con gradiente apico-basal, sin cambios significativos respecto a examen previo. Persiste las opacidades nodulares basales bilaterales, sin cambios significativos respecto a examen previo. No han aparecido nuevos imágenes sugerentes de condensación. No se observa derrame pleural ni derrame pericárdico. Corazón de tamaño normal. Grandes vasos mediastínicos de trayecto y calibre normales. Ateromatosis cálcica de la aorta, arterias coronarias y vasos supra-aórticos. Linfonodos mediastínicos menores de 10 mm, sin cambios. Cambios degenerativos de la columna dorsal y acuñamiento anterior del cuerpo vertebral de T11.

Impresión diagnóstica:
Examen sin evidencias de tromboembolismo pulmonar. Fibrosis pulmonar tipo UIP, sin cambios significativos. Resto del examen sin cambios significativo.